INFORME DE TC DE TÓRAX

HALLAZGOS:
Árbol traqueo-bronquial principal permeable, con engrosamiento de su pared posterior, de predominio en su segmento proximal, la que se encuentra en estrecho contacto con colección hidroaérea dependiente del esófago. Engrosamiento parietal focal excéntrico y heterogéneo del tercio superior y medio esofágico, de aspecto neoplásico, de aproximadamente 26 mm de grosor hacia su pared lateral derecha y 10 cm de diámetro céfalocaudal, asociado a colección hidroaérea de 10 x 5 x 14 cm de diámetros transverso, ánteroposterior y céfalocaudal respectivamente. Esta colección se extiende a la región cervical baja y tercio superior del hemitórax izquierdo en relación a la cisura. No se observan imágenes de condensación. Múltiples nódulos sólidos en hemitórax izquierdo, los de mayor tamaño de 5 mm (imagen 140 y 193) en el segmento anterior del LSI y língula, y de 6 mm (imagen 213) en el segmento anteromedial del LII. Superficies pleurales y pericardio sin alteraciones. Corazón de tamaño normal. Grandes vasos mediastínicos de trayecto y calibre normales. Se observa que la colección descrita se encuentra en estrecho contacto del arco aórtico y origen de arteria carotídea común y subclavia izquierdas. Escasa ateromatosis aórtica. Múltiples adenopatías cervicales bajas, paratraqueales, para-aórticas, subaórticas, hiliares y del ligamento gastroesofágico. La de mayor tamaño de hasta 20 mm en ligamento gastroesofágico. Lesiones hipodensas en arcos costales anteriores de D5 y D10 a izquierda, que pueden corresponder a secuelas traumáticas. Espondilosis dorsal. Divertículos de colon sin signos de complicación.

IMPRESIÓN:
Lesión de aspecto neoplásico del tercio proximal y medio del esófago. Colección hidroaérea en mediastino posterior, dependiente del esófago que se extiende a la región cervical inferior y tercio superior del hemitórax izquierdo. Esta se encuentra en estrecho contacto con la pared posterior de la tráquea la que se observa engrosada y arco aórtico. Esta colección puede estar en contexto de perforación esofágica. Múltiples adenopatías cervicales bajas, mediastínicas y en ligamento gastrohepático. Nódulos pulmonares izquierdos, indeterminados. Ateromatosis aórtica. Divertículos de colon sin signos de complicación.